TC de tórax

Hallazgos:
Adecuada opacificación de la arteria pulmonar y sus ramas. Artefacto de movimiento cardiaco que limita la evaluación. No se observa defectos de llene en el árbol arterial pulmonar compatibles con trombos. Dilatación ventricular derecha, con relación VD/VI > 1, sin cambios. Aorta, vasos supra-aorticos y arteria pulmonar de calibre y trayecto conservados. No se observa adenopatías mediastínicas ni hiliares. No se observa derrame pleural. Opacidad nodular en el segmento basal posterior del LII de leve mayor tamaño, mide 18 mm (medía 17 mm), con leve mayor tamaño de las imágenes cistoideas (im 195). El nódulo del segmento basal lateral del LII descrito previamente, impresiona corresponder a una estructura vascular (im 174). No se observa nuevos nódulos. Esqueleto torácico sin lesiones traumáticas ni infiltrativas evidentes.

Impresión:
Sin evidencias de TEP. Opacidad nodular del lóbulo inferior izquierdo, de discreto mayor tamaño. Resto sin cambios significativos.